Hallazgos:
Se obtiene adecuada representación del tronco de la arteria pulmonar, sus ramas principales, lobares, segmentarias y subsegmentarias. Imagen de trombo en ramas del segmento superior del lóbulo inferior derecho y del segmento basal posterior del lobulo inferior derecho La arteria pulmonar mide 2,5 cm de diámetro. Aorta y troncos supraaórticos de calibre normal, permeables. Árbol tráqueo-bronquial principal permeable. Pulmones bien insuflados, sin sombras de condensación ni nódulos. No se observa derrame pleural. No se observa linfonodos mediastínicos aumentados de tamaño. Corazón de tamaño normal.

Impresión:
Tromboembolia pulmonar segmentaria y subsegmentaria, sin evidencias de sobrecarga del VD